Hallazgos:
Extenso derrame pleural derecho sin evidencias de loculación. No se observa engrosamiento ni realce de las hojas pleurales con el medio de contraste. Condensación del lóbulo inferior derecho en forma casi global, así como parcial del segmento medial del lóbulo medio. Ambos posiblemente corresponden a fenómenos de atelectasia pasiva secundario al derrame pleural. Cambios post quirúrgicos en mediastino por cirugía de recambio valvular reciente. Electrodo marcapaso con su extremo distal en pared lateral del ventrículo izquierdo a través del seno coronario. Arbol traqueobronquial principal permeable. Cámaras cardiacas aumentadas de tamaño. Calcificaciones parietales aórticas. Asas de alambre en relación a esternotomía media.